TC de tórax

Hallazgos:
Examen técnicamente adecuado, con buena opacificación de la arteria pulmonar y sus ramas. No se observan defectos de llene en el árbol arterial pulmonar compatibles con trombos. Tronco de la arteria pulmonar levemente aumentado de tamaño, mide 30 mm de diámetro. Cámaras cardiacas de tamaño conservado, con relación VD/VI < 1. Aorta de trayecto marcadamente tortuoso y con placas ateromatosas parcialmente calcificadas ya conocidas. En particular en este estudio no dirigido, no se logra evaluar las placas ulceradas de la aorta torácica descendente. Troncos supraaórticos elongados, con placas ateromatosas calcificadas. Calcificaciones en vasos coronarios. No se observan linfonodos mediastínicos mayores de 10 mm. Pericardio sin alteraciones. Disminución del derrame pleural izquierdo, siendo actualmente laminar. Árbol traqueo-bronquial principal permeable. No se observan imágenes de condensación. Pequeño nódulo sólido parcialmente calcificado en língula superior de 5 mm (imagen 161), sin cambios. Diminución de volumen del lóbulo inferior izquierdo, con ascenso del hemidiafragma y atelectasias subsegmentarias de los segmentos superior y basales posterior y lateral. Esqueleto torácico sin lesiones destructivas evidentes. Cambios degenerativos de la columna vertebral.

Impresión:
Examen sin evidencias de tromboembolismo pulmonar. Ateromatosis aortocoronaria y de vasos supraaórticos. Derrame pleural laminar izquierdo y ascenso del hemidiafragma ipsilateral.